Descripción de hallazgos:
Examen limitado por artefacto de movimiento. Catéter venosos central con extremo distal insinuándose a aurícula derecha. Árbol tráqueo-bronquial principal permeable. Grandes vasos mediastínicos de trayecto y calibre normal. Pulmones hipoinsuflados. Condensación basal derecho, con aspecto de atelectasia subsegmentaria. Opacidad en vidrio esmerilado difuso en ambos lóbulos inferiores. No se observa derrame pleural. No se observa linfonodos mediastínicos aumentados de tamaño. Corazón de tamaño normal. No se observa derrame pericárdico. Pequeña calcificación en el lóbulo tiroideo derecho. Signos de gastrectomía subtotal y hernia hiatal por deslizamiento.

Impresión:
Condensación atelectásica basal derecha. Opacidad en vidrio esmerilado difuso en ambas lóbulos inferiores, de carácter inespecífico. Puede ser secundario a hipoinsuflación. Pequeña calcificación en el lóbulo tiroideo derecho. Se sugiere evaluar por ecografía.